HALLAZGOS:
Árbol traqueo-bronquial principal permeable. Pulmones adecuadamente insuflados, sin imágenes de condensación. Han disminuido levemente de tamaño los nódulos pulmonares bilaterales. Los nódulos de mayor tamaño en el campo pulmonar izquierdo son: uno del lóbulo superior que medía 19 mm, mide en este control 17 mm (imagen 184), uno del lóbulo inferior que medía 18 mm, mide 15 mm (imagen 262). En el campo pulmonar derecho un nódulo del lóbulo superior de 12 mm, mide 10 mm (imagen 216). No se observan otros nódulos pulmonares. Superficies pleurales y pericardio sin alteraciones. Corazón de tamaño normal. Grandes vasos mediastínicos de trayecto y calibre normales. Ateromatosis cálcica aórtica y de vasos supraaórticos. Linfonodos mediastínicos de tamaño menor a 10 mm, sin cambios significativos. No se observan lesiones óseas infiltrativas. Cambios degenerativos de la columna dorsal. Reservorio de quimioterapia en pared torácica anterior derecha, con extremo distal del catéter venoso en vena cava superior.

IMPRESIÓN DIAGNÓSTICA:
Nódulos pulmonares bilaterales presentan leve disminución de su tamaño.